Informe de TC de tórax

Hallazgos:
En este estudio no dirigido se identifica defectos de llene centrales y dilatación en el aspecto más distal de la arteria pulmonar derecha con extensión hacia ramas segmentarias de lóbulo inferior derecho. Similares hallazgos se observa en ramas segmentarias lingulares. Árbol traqueo-bronquial principal permeable. Pequeño divertículo traqueal en el aspecto posterolateral derecho, sin signos complicación Múltiples nódulos bilaterales redondeados con densidad partes blandas en el mayor de aproximadamente 14 mm en segmento basal posterior izquierdo. No se identifica derrame pleural. Cámaras cardiacas de tamaño conservado, con relación VD/VI < 1. Leve derrame pericárdico Tronco de la arteria pulmonar de 24 mm de diámetro. Aorta elongada. Ateromatosis parcialmente calcificada aortocoronaria. Resto de los grandes vasos mediastínicos de trayecto y calibre normales. No se observan linfonodos mediastínicos aumentados de tamaño. Esqueleto torácico visible sin lesiones traumáticas ni destructivas evidentes. Pequeña hernia hiatal por deslizamiento.

Impresión:
Signos de tromboembolismo pulmonar de aspecto reciente segmentario bilateral sin sobrecarga ventricular derecha. Nódulos pulmonares bilaterales compatibles con metástasis de primario conocido. Leve derrame pericárdico. Ateromatosis aortocoronaria. Pequeña hernia hiatal por deslizamiento.